Tomografía computada de tórax

Descripción de hallazgos:
Artefacto de movimiento que limita la relación el examen, en particular a nivel basal. Tráquea y bronquios principales permeables. Pulmones adecuadamente insuflados, sin imágenes de condensación ni nódulos sospechosos. Opacidades en vidrio esmerilado aisladas en el lóbulo superior izquierdo. No se observa neumotórax ni derrame pleural. Corazón de tamaño normal. Pericardio sin alteraciones. Grandes vasos mediastínicos de trayecto y calibre conservados No se identifica linfonodos mediastínicos aumentado de tamaño. Presencia de tejido tímico en mediastino anterior. Fractura conminuta de clavícula izquierda con fragmentos de aproximadamente 35 y 30 mm, sin compromiso de los vasos subclavios. También se aprecia fractura costal no desplazada en el segundo arco costal anterior izquierdo. No se identifican otras lesiones óseas traumáticas.

Impresión:
Fractura conminuta de la clavícula izquierda. Fractura costal no desplazada del segundo arco costal anterior izquierdo. Opacidades en vidrio esmerilado en el lóbulo superior izquierdo, las que pueden tener un origen inflamatorio.